TC de tórax
Descripción de hallazgos: Vía aérea principal permeable. Divertículo traqueal posterolateral derecho, sin signos de complicación. Leve engrosamiento parietal bronquial difuso. Bronquiectasias quísticas en el lóbulo superior derecho, con mayor compromiso del segmento posterior, algunas con escaso contenido. El lóbulo superior derecho presenta menor calibre de las estructuras vasculares y menor densidad que el resto del parénquima, así como impactaciones mucosas en la vía aérea distal. No se observan focos de condensación ni nódulos pulmonares, salvo pequeño nódulo calcificado del lóbulo superior izquierdo, benigno. No se observa derrame pleural ni neumotórax. Grandes vasos mediastínicos de calibre normal. Escasas placas de ateroma parcialmente calcificadas parietales en aorta descendente proximal. Dilatación de arterias bronquiales derechas, se dirigen al lóbulo superior, hasta 3 mm. Aumento difuso de tamaño de la glándula tiroides, con densidad heterogénea. No se identificaron linfonodos mayores de 10 mm ni lesiones óseas de carácter agresivo.
Impresión diagnóstica: Bronquiectasias y signos de bronquiolitis constrictiva en el lóbulo superior derecho. Leve dilatación de arterias bronquiales derechas. Ateromatosis aórtica. Bocio difuso.